Informe de TC de tórax
Descripción de hallazgos: Vía aérea principal permeable. No se observa nódulos sospechosos ni focos de condensación. No se identifica derrame pleural. Superficie pleural lisa. Grandes vasos del mediastino permeables y de calibre conservado. Placas de ateroma parietales calcificadas aórticas y en troncos supraaórticos. Tronco pulmonar de calibre conservado, sin embargo, sus ramas principales están dilatadas. Corazón aumentado de tamaño a expensas de las cámaras derechas. Calcificaciones en arterias coronarias. No se identifica adenopatías mediastínicas ni hiliares. Glándula tiroides muy pequeña. Esqueleto torácico sin lesiones destructivas.
Impresión diagnóstica: Cardiomegalia, a expensas de cámaras derechas. Ateromatosis aortocoronaria.